TC de tórax

Descripción de hallazgos:
Atelectasia cicatricial parcial del lóbulo superior derecho con dilatación bronquial y opacidades lineales cicatriciales. Granulomas calcificados en ambos lóbulos superiores. Nódulo de 5 mm en el lóbulo medio. Moderado-severo enfisema pulmonar centrolobulillar y paraseptal mayor en la mitad superior de ambos pulmones. No se observan focos de consolidación pulmonar. La arteria pulmonar principal mide 26 mm. Aorta ascendente mide 35 mm y la aorta descendente 24 mm. Corazón de tamaño normal. Linfonodos mediastínicos normales.

Impresión:
Moderado a severo enfisema pulmonar. Atelectasia cicatricial y bronquiectasias en el lóbulo superior derecho como secuelas de tuberculosis. Pequeño nódulo pulmonar no calcificado en el lóbulo medio de naturaleza indeterminada.